Informe de TC de tórax
Hallazgos: Examen técnicamente adecuado, con buena opacificación de la arteria pulmonar y sus ramas. No se observan defectos de llene en el árbol arterial pulmonar compatibles con trombos. Tronco de la arteria pulmonar de 27 mm de diámetro. La rama pulmonar derecha mide 31 mm. Cámaras cardiacas de tamaño conservado, con relación VD/VI menor a 1. Grandes vasos mediastínicos sin alteraciones. Adenopatía hiliar derecha de 18 mm. Pericardio sin alteraciones. Árbol traqueo-bronquial principal permeable. Bandas atelectásicas bibasales. Pulmones adecuadamente insuflados, sin imágenes de condensación ni nódulos sospechosos. Derrame pleural bilateral marginal. Fracturas costales en el bilaterales antiguas y fractura por aplastamiento cuerpos vertebrales dorsales T6 y T7
Impresión: Examen sin evidencias de tromboembolismo pulmonar. Derrame pleural marginal bilateral. Adenopatía hiliar derecha inespecífica.